Informe de TC de tórax

Hallazgos:
Vía aérea principal permeable, con secreciones en la tráquea y bronquio fuente derecho. Dilatación de la tráquea y bronquios principales, así como dilataciones cilíndricas de los bronquios del lóbulo inferior izquierdo. Enfisema pulmonar paraseptal sustancial y centrolobulillar leve, leve aumento de tamaño de los espacios quísticos enfisematosos del lóbulo inferior derecho. No se observa focos de condensación ni nódulos de carácter sospechoso. Bandas parenquimatosas asociadas a leve retículo y bronquiolectasias por tracción subpleurales basales, estables. No se observa derrame pleural. Grandes vasos mediastínicos de calibre normal, con calcificaciones parietales en la aorta y los troncos supraaórticos. Corazón de tamaño normal. Calcificaciones coronarias y en el plano valvular aórtico. No se observa derrame pericárdico. Linfonodos mediastínicos e hiliares de tamaño normal, algunos calcificados en el hilio izquierdo. Pequeña hernia hiatal por deslizamiento. No se observa lesiones óseas de carácter infiltrativo.

Impresión:
Enfisema y signos de fibrosis pulmonar, estable. Ateromatosis aortocoronaria. Hernia hiatal.